TC de tórax

Hallazgos:
Nódulo tiroideo derecho, de 17 x 11 mm. Árbol tráqueo-bronquial principal permeable. Grandes vasos mediastínicos de trayecto y calibre normal, con calcificaciones parietales en aorta torácica. Nódulo de 3 mm. en el segmento superior del lóbulo inferior izquierdo. Bandas atelectásicas basales izquierdas. No se observa derrame pleural. No se observa linfonodos mediastínicos aumentados de tamaño. Corazón de tamaño normal. En cuadrantes superiores de mama izquierda se ve un nódulo de 14 mm. de forma irregular. No se demostró lesiones óseas.

Impresión diagnóstica:
Nódulo pulmonar izquierdo, de naturaleza indeterminada. Nódulo tiroideo derecho, se sugiere caracterizar con ultrasonido. Imagen descrita en mama izquierda se sugiere valorar complementariamente con mamografía.